TOMOGRAFÍA COMPUTADA DE TÓRAX

DESCRIPCIÓN DE HALLAZGOS:
Arbol traqueobronquial principal permeable. Grandes vasos mediastínicos de trayecto y calibre normal. Ateromatosis cálcica del arco aórtico. Pulmones bien insuflados, se observa foco de condensación en el segmento posterior del lóbulo superior derecho. Pequeños y escasos focos de relleno alveolar peribroncovascular en lóbulos inferiores No se observa derrame pleural ni neumotórax. No se observan linfonodos mediastínicos aumentados de tamaño. Pequeño nódulo calcificado de 4 mm en el pulmón izquierdo. Corazón de tamaño normal.

IMPRESIÓN DIAGNÓSTICA:
Foco de condensación en el lóbulo superior derecho sospechoso de neumonía. Ateromatosis cálcica del arco aórtico.